Informe de TC de tórax
Hallazgos: Examen limitado por artefacto metálico. Árbol traqueo-bronquial principal permeable. Atelectasias subsegmentarias basales derechas y basal anteromedial izquierda. No se observa focos de condensación. Nódulo sólido de 4 mm en el segmento apical del lóbulo inferior derecho (imagen 107). No se observa derrame pleural. Corazón de tamaño normal. No se observa derrame pericárdico. Grandes vasos mediastínicos de trayecto y calibre normales. No se observa linfonodos mediastínicos ni hiliares aumentados de tamaño. No se observa lesiones óseas destructivas en el esqueleto torácico. Cambios postquirúrgicos de la columna dorso-lumbar elementos metálicos de osteosíntesis, asociado a marcada escoliosis. Hipoplasia de la 6ta costilla derecha.
Impresión diagnóstica: Pequeño nódulo pulmonar de aspecto indeterminado, se sugiere controlar con tomografía computada de baja dosis en un año. Atelectasias subsegmentarias bibasales. Cambios postquirúrgicos de la columna dorso-lumbar.